INFORME DE TC DE TÓRAX

DESCRIPCIÓN DE HALLAZGOS:
Árbol traqueo-bronquial principal permeable. Nódulo pulmonar solido en segmento apicoposterior del LSI , mide 4 mm. Enfisema pulmonar centrolobulillar. Leve derrame pleural derecho y en moderada cantidad a izquierda asociado a condensación atelectásicas. Bandas atelectásicas bilaterales. Aumento del tamaño del corazón. Placas de ateroma calcificadas coronaria Grandes vasos mediastínicos de trayecto normal. La aorta en su segmento abdominal superior, inmediatamente infradiafragmático, presenta imagen compatible un dilatación aneurismática , con calcificaciones parietales, que impresiona medir hasta 120 x 64 mm, con signos de rotura caracterizado por material denso, de aspecto hemático, en el espacio para renal posterior izquierdo. Bocio difuso , con lesiones nodulares hipodensas bilaterales

IMPRESIÓN:
Hallazgos sugerentes de corresponder a un aneurisma de aorta abdominal roto caracterizado por imagen compatible con hemoretroperitoneo, considerar estudio con AngioTC. Derrame pleural bilateral mayor a izquierda. Ateromatosis aorto-coronaria Bocio difuso, con lesiones hipodensas bilateral